Informe de TC de tórax
Hallazgos: Adecuado contraste de arteria pulmonar y ramas segmentarias. Defectos de llene que comprometen la rama principal derecha de la arteria pulmonar y ramas segmentarias de los lóbulos superiores, lóbulo medio y segmentos basales de lóbulos inferiores compatibles con trombos. Arteria pulmonar a nivel de la bifurcación de calibre normal, mide 24 mm. Cámaras cardiacas aumentadas de tamaño normal, con rectificación del septo y relación VD/VI mayor a 1. Calcificaciones en arterias coronarias. Aorta permeable y de calibre normal, con algunas placas de ateroma calcificadas parietales. Árbol tráqueo-bronquial principal permeable. Leve enfisema centroacinar. Pulmones bien insuflados, sin imágenes de condensación. Nódulo subpleural en segmento apicoposterior del lóbulo superior izquierdo de 7 mm. No se observa derrame pleural. No se observa linfonodos mediastínicos aumentados de tamaño.
Impresión diagnóstica: Tromboembolismo pulmonar bilateral con signos de sobrecarga ventricular derecha. Ateromatosis cálcica aórtica y de arterias coronarias. Nódulo subpleural izquierdo. Leve enfisema.